TC de tórax
Hallazgos: Árbol tráqueo-bronquial principal permeable. Grandes vasos mediastínicos de trayecto y calibre normales, sin imágenes espontáneamente hiperdensas. Pulmones bien insuflados, sin imágenes de condensación. No se observa derrame pleural ni neumotórax. No se observa linfonodos mediastínicos aumentados de tamaño. No hay evidentes focos de fractura en imágenes con algoritmo óseo. Corazón de tamaño normal.
Impresión: Examen sin hallazgos patológicos.